ANTECEDENTES CLÍNICOS: Insuficiencia respiratoria.
DESCRIPCIÓN DE HALLAZGOS: Vía aérea principal permeable. Engrosamiento bronquial difuso bilateral de bronquios principales y segmentarios con tapones mucosos hacia distal. Pequeño foco de condensación - atelectasia en el segmento basal posterior del lóbulo inferior izquierdo. Pequeños áreas de vidrio esmerilado peribronquiales en el lóbulo inferior izquierdo, língula y en el segmento posterior del lóbulo superior derecho. Leve enfisema pulmonar paraseptal y trazas de centroacinar. No se observan nódulos pulmonares mayores a 5 mm de diámetro. Pericardio fino. No se observa derrame pleural. Corazón de tamaño normal. Grandes vasos mediastínicos de calibre y trayecto normales. Placas ateromatosas calcificadas aórticas, coronarias y en vasos supra-aórticos. Linfonodo de 12 mm sub-aórtico. Espondilosis dorsal. No se observan lesiones óseas traumáticas ni destructivas en el esqueleto torácico. Hernia hiatal por deslizamiento.
IMPRESIÓN: Condensación - atelectasia pulmonar en el lóbulo inferior izquierdo y pequeños focos de vidrio esmerilado peribronquiales, que podrían ser de causa infecciosa. Pequeña adenopatía sub-aórtico, inespecífica. Ateromatosis calcificada aorto-coronaria y de vasos supra-aórticos. Hernia hiatal. Mínimo enfisema pulmonar.